Informe de TC de tórax

Hallazgos:
Árbol tráqueo-bronquial principal permeable. Pulmones adecuadamente insuflados, sin imágenes de condensación. En segmento basal lateral del lóbulo inferior derecho se observa nódulo de 3 mm (imagen 284). En segmento lateral del lóbulo medio derecho se observa nódulo de 6 mm (imagen 233). Superficies pleurales y pericardio sin alteraciones. Corazón de tamaño normal. Grandes vasos mediastínicos de trayecto y calibre normales. Ateromatosis aórtica. En mediastino alto, paraesofágico izquierdo y haciendo cuerpo con el lóbulo izquierdo de la glándula tiroides se observa un nódulo hipodenso de 24 mm (imagen 42) que plantea como primera posibilidad un nódulo tiroideo parcialmente intratorácico, lo que se podría corroborar con ultrasonido. No se observan linfonodos mediastínicos aumentados de tamaño. Esqueleto torácico sin lesiones.

Impresión diagnóstica:
Nódulos pulmonares de naturaleza indeterminada. Nódulo infra tiroideo izquierdo, que parece depender del lóbulo izquierdo de la glándula, lo que se sugiere corroborar con ultrasonido.